Tomografía computada de tórax
Antecedentes: Trauma tórax alta energía.
Descripción de hallazgos: Tráquea y bronquios principales permeables. No se identifican imágenes de condensación ni nódulos pulmonares sospechosos. Grandes vasos mediastínicos de calibre y trayecto normal. Superficie pleural y pericardio sin alteraciones. Corazón de tamaño normal. No se identifican adenopatías mediastínicas. Esqueleto torácico sin lesiones destructivas ni infiltrativas evidentes.
Impresión: Examen sin hallazgos patológicos.